Tomografía computada de tórax
Hallazgos: Árbol traqueo bronquial principal permeable. Pulmones sin imágenes de condensación ni nódulos sospechosos. Superficies pleurales y pericardio sin alteraciones. Corazón de tamaño normal. Grandes vasos mediastínicos de trayecto y calibre normales. Adenopatías mediastínicas prevasculares y paraaórticas, la de mayor tamaño con centro hipodenso de aspecto necrótico, que mide 32 x 21 mm. No se observan adenopatías hiliares. Esqueleto torácico sin lesiones traumáticas ni destructivas. En cortes de abdomen superior se identifica masa hipodensa en la cabeza pancreática de aproximadamente 52 x 42 mm.
Impresión: Adenopatías mediastínicas con centro necrótico de aspecto secundario. Masa en cabeza pancreática de aspecto neoplásico.